TC de tórax

Descripción de hallazgos:
Control de dilatación de la aorta ascendente con compromiso de la raíz aórtica, sin signos de complicación actual. En el presente estudio las medidas de la aorta son las siguientes: Anillo valvular: 31 mm. Región sinusal: 52 mm. Región tubular de aorta ascendente: 46 mm. Aorta ascendente distal: 39 mm. Cayado aórtico: 40 mm. Istmo: 35 mm. Aorta descendente: 28 mm. Aorta infradiafragmática: 29 mm. Aorta a la altura del tronco celíaco: 26 mm. Aorta a la altura de la arteria mesentérica superior: 25 mm. Aorta a la altura de las arterias renales: 23 mm. Aorta infrarrenal: 20 mm. Se identifica ateromatosis parcialmente calcificada del arco aórtico, de la aorta descendente, de las arterias coronarias y del origen de los troncos supraaórticos. Troncos supraaórticos permeables y calibre conservado. Tronco de la arteria pulmonar de calibre conservado, mide 29,1 mm. La rama derecha mide 36 mm y la izquierda 31 mm, ambas afinándose hacia distal. Corazón de tamaño normal. No se observan linfonodos mediastínicos aumentados de tamaño. Vía aérea central permeable. Parénquima pulmonar sin focos de condensación o nódulos sospechosos. No se observa derrame pleural. Espondilosis dorsal multisegmentaria.

Impresión diagnóstica:
Control de aneurisma de aorta ascendente con compromiso de la raíz aórtica, la cual no muestra variaciones significativas con el estudio previo. Ateromatosis aortocoronaria.